TC de tórax

Descripción de hallazgos:
Vía aérea principal permeable. Dilatación bronquial cilíndrica en lóbulo medio y lóbulos inferiores. No se observa focos de condensación. Nódulo sólido de 6 mm en el segmento apicoposterior del lóbulo superior izquierdo (imagen 55). Bandas atelectásicas bibasales. No se observa derrame pleural. Grandes vasos mediastínicos permeables y de calibre normal. Corazón de tamaño normal, no se observa derrame pericárdico. No se observaron adenopatías ni lesiones óseas de carácter agresivo.

Impresión:
Bronquiectasias bilaterales. Nódulo pulmonar del lóbulo superior izquierdo, de naturaleza indeterminada. Se sugiere controlar en 6 a 12 meses.